TC DE TÓRAX

HALLAZGOS:
Tráquea y bronquios principales permeables, de calibre normal. Foco de relleno alveolar y en vidrio esmerilado panlobares, de predominio periférico y en lóbulos superiores. Bandas parenquimatosas en língula y ambos lóbulos inferiores. No observo derrame pleural ni neumotórax. Adenopatías subcarinales de hasta 16 mm. Corazón de tamaño normal. Sin derrame pericárdico. Grandes vasos mediastínicos de trayecto y calibre normal. Esqueleto torácico sin lesiones infiltrativas ni traumáticas evidentes. Hígado disminuido de densidad.

IMPRESIÓN DIAGNÓSTICA:
Hallazgos descritos son altamente sugerentes de neumonía por COVID. Adenopatías mediastínicas. Esteatosis hepática.